Hallazgos:
Árbol traqueo-bronquial principal permeable. No se observan focos de condensación ni nódulos pulmonares de aspecto sospechoso. Leve enfisema pulmonar paraseptal. Superficies pleurales y pericardio sin alteraciones. Corazón de tamaño normal. Grandes vasos mediastínicos de trayecto y calibre normal. Pequeña calcificación parietal en la raíz aórtica. No se identifican linfonodos mayores de 10 mm. No se observan lesiones óseas de aspecto sospechoso.

Impresión:
Leve enfisema pulmonar.